Hallazgos:
Vía aérea principal permeable. Leve dilatación bronquial en el lóbulo inferior derecho, en los segmentos basales. No se observa focos de condensación ni nódulos pulmonares sospechosos. Pequeños nódulos calcificados derechos, benigno. Nódulo de 3 mm en el segmento basal anteromedial del lóbulo inferior izquierdo (imagen 212). Área de fibrosis focal en la región medial del lóbulo inferior derecho, en relación a osteofitos prominentes de la columna dorsal. Mínimo enfisema pulmonar paraseptal. No se observa derrame pleural. Grandes vasos mediastínicos permeables y de calibre normal. Corazón de tamaño conservado. No se observa derrame pericárdico. Linfonodos mediastínicos paratraqueales inferiores bilaterales, subaórticos, subcarinales, paracardíacos derechos e hiliares bilaterales de hasta 13 mm en la región paratraqueal inferior derecha. Pequeños nódulos hipodensos tiroideos derechos. Esqueleto torácico sin lesiones infiltrativas.

Impresión:
Adenopatías mediastínicas e hiliares bilaterales. Escasas bronquiectasias cilíndricas en el lóbulo inferior derecho. Pequeño nódulo pulmonar del lóbulo inferior izquierdo de naturaleza indeterminada.